Informe de TC de tórax

Hallazgos:
Tráquea y bronquios permeables y de calibre normal. No se observan focos de condensación. Nódulos calcificados de aspecto residual en el lóbulo medio. Pequeño nódulo de 4 mm. en el segmento basal lateral de lóbulo inferior izquierdo que no era evidente en estudio previo. Grandes vasos de configuración y calibre conservado. Corazón de tamaño normal. Linfonodos mediastínicos sin alteración. Pequeñas lesiones líticas en cuerpos vertebrales, esternón y escápulas. Nódulo tiroideo derecho de 18 mm.

Impresión:
Lesiones osteolíticas concordantes con el diagnóstico de mieloma. Pequeño nódulo pulmonar en el lóbulo inferior izquierdo de naturaleza indeterminada. Nódulo tiroideo derecho.